TC de tórax
Descripción de hallazgos: Árbol traqueo-bronquial principal permeable. Derrame pleural leve bilateral, con fenómenos de atelectasia pasiva en el parénquima pulmonar adyacente. No se observan focos de condensación. Nódulo calcificado de 3 mm en el segmento apicoposterior del LSI. Corazón levemente aumentado de tamaño. Derrame pericárdico leve. Grandes vasos mediastínicos de trayecto y calibre conservado. Placas ateromatosas a nivel del nivel del cayado aórtico, arterias coronarias y vasos supraaórticos, algunas de ellas calcificadas. Linfonodos calcificados en la ventana aorto-pulmonar. Ascenso del hemidiafragma derecho. Colelitiasis Dilatación de la vía biliar intra y extrahepática, mide 9 mm a nivel del porta hepatis, asociada a la presencia de 2 imágenes densas de 8 mm a nivel del colédoco intrapancreatico. No se observan lesiones óseas destructivas.
Impresión diagnóstica: Derrame pleural bilateral asociado a fenómenos atelectásicos bibasales. Derrame pericárdico leve. Colelitiasis Dilatación de la vía biliar intra y extrahepática asociada a coledocolitiasis.